Tomografía computada de tórax

Hallazgos:
Disminución de calibre de la aorta a nivel del istmo con diámetro mínimo de 11 mm, sin variaciones significativas. Dilatación de la raíz aórtica, sus medidas son: plano valvular 27 x 21 mm, región sinusal 41 x 46 x 47 mm, unión sinotubular de 48 x 45 mm, aorta ascendente 48 x 49 mm, medidas estables respecto a estudio previo. Emergencia de arterias coronarias normal. Válvula aórtica tricúspide, sin calcificaciones y adecuada coaptación de sus velos en el presente estudio. Aorta descendente proximal mide 40 x 45 mm. No se identifica hematomas murales ni flap de disección. Troncos supraaórticos elongados, con placas de ateroma calcificadas en el segmento proximal de la subclavia derecha. Leve circulación colateral, dependiente de arteria torácicas interna y subclavias. Corazón de tamaño aumentado, por leve dilatación biventricular, con hipertrofia concéntrica de cavidad ventricular izquierda, la pared septal mide 13 mm y la pared lateral 8 mm. Calcificaciones en arterias coronarias. Arteria pulmonar de calibre normal. Tráquea y bronquios de calibres conservados. No se identifican lesiones nodulares pulmonares sospechosas ni áreas de condensación. No hay evidencia de derrame pleural. No se visualiza adenopatías mediastínicas ni axilares. Esqueleto torácico sin lesiones destructivas.

Impresión:
Dilatación de raíz aórtica, aorta ascendente y aorta descendente proximal, estable. Coartación aórtica leve, también estable. Cardiomegalia leve e hipertrofia ventricular izquierda. Calcificación en arterias coronarias.